TC DE TÓRAX

DESCRIPCIÓN DE HALLAZGOS:
Árbol tráqueo-bronquial principal permeable. Se identifica alteración de la arquitectura pulmonar caracterizada por retículo intralobulillar de distribución basal y periférica asociada a algunas bronquioloectasias por tracción. No se observa panal ni atrapamiento aéreo. Respecto a estudio previo no hay cambios significativos respecto al compromiso pulmonar descrito. No se observa imágenes de condensación ni nódulos mayores de 4 mm. Superficies pleurales y pericardio sin alteraciones. Corazón de tamaño normal. Tronco de la arteria pulmonar de calibre normal. Grandes vasos mediastínicos de trayecto y calibre normales. No se observa linfonodos mediastínicos aumentados de tamaño. Esqueleto torácico sin lesiones traumáticas ni infiltrativas evidentes. Discretos signos de espondilosis dorsal multisegmentaria.

IMPRESIÓN:
Enfermedad pulmonar difusa con discretos elementos de fibrosis, con patrón de posible UIP. Permanece morfológicamente estable al comparar con estudio previo.